Informe de TC de tórax
Hallazgos: Vía aérea principal permeable, secreciones traqueales, engrosamiento difuso de las paredes bronquiales. Enfisema paraseptal sustancial, con bulas bilaterales, la mayor en el segmento superior del lóbulo inferior derecho de 38 mm de espesor. Enfisema centrolobulillar moderado. Atelectasias en banda bibasales. Focos de condensación y vidrio esmerilado subpleurales en el segmento posterior del lóbulo superior derecho y en el lóbulo medio, adyacentes a las cisuras. Vidrio esmerilado apical derecho. No se observa nódulos de carácter sospechoso. Tubo pleural derecho con extremo apical en el espacio pleural derecho. Derrame pleural laminar derecho. Grandes vasos mediastínicos de calibre conservado. Corazón de tamaño normal. No se observaron adenopatías. Mínimo enfisema de partes blandas en el sitio entrada del tubo pleural. No se observan lesiones óseas de carácter agresivo. Calcificación hepática derecha de 4 mm.
Impresión: Leve hidroneumotórax derecho, drenado. Enfisema pulmonar con bulas bilaterales, según lo descrito. Focos de condensación y vidrio esmerilado pulmonares derechos, que pueden estar dados por colapso - reexpansión pulmonar secundarios al neumotórax.